Descripción de hallazgos: Lesión residual paramediastinica en el lóbulo superior izquierdo, con bronquios agrupados y dilatados. No presenta cambios. Nódulo en vidrio esmerilado de 4 mm a nivel del lóbulo medio, sin cambios. No se identifican otras lesiones nodulares de aspecto sospechoso. No se observa derrame pleural. Leve derrame pericárdico sin cambios. Corazón de tamaño normal. Arteria subclavia derecha aberrante de curso retroesofágico. Resto de grandes vasos mediastínicos de trayecto y calibre normales. No se observa linfonodos mediastínicos aumentados de tamaño ni lesiones óseas de aspecto agresivo. Reservorio de quimioterapia en el espacio subcutáneo pectoral izquierdo con catéter cuyo extremo distal se ubica en vena cava superior.
Impresión diagnóstica: Control Ca pulmonar LSI. Lesión residual sin cambios. Nódulo pulmonar derecho sin cambios. Derrame pericárdico leve.